Hallazgos:
Examen técnicamente limitado por artefacto de movimiento, con buena opacificación de la arteria pulmonar y sus ramas. Ramas de la arteria pulmonar sin defectos categóricos sugerentes de trombos. Se observan imágenes hipocaptantes en relación a ramas basales de arterias pulmonares de ambos lados. Estos hallazgos podrían corresponder a imágenes prestadas por movimiento, impresionando menos posible que corespondan a trombos. Tronco de la arteria pulmonar de 28 mm de diámetro. Cámaras cardiacas aumentadas de tamaño, con relación VD/VI < 1. Grandes vasos mediastínicos de calibre conservado. Calcificaciones parietales en el arco aórtico. Adenopatías subaórticas y paratraqueales inferiores derechas de hasta 11mm de diámetro menor. Superficies pleurales y pericardio sin alteraciones. Árbol traqueo-bronquial principal permeable. Pulmones hipoinsuflados. Extensas opacidades en vidrio esmerilado en ambos campos pulmonares. En lóbulo superiores con respeto de la zona subpleural, y hacia los lóbulo inferiores, de distribución parcheada. No se observa engrosamiento septal. Pequeño foco de condensación del segmento basal posterior del lóbulo inferior izquierdo. Nódulo sólido de 6,5mm, de bordes mal definidos en el segmento basal anterior del lóbulo inferior derecho. Hernia hiatal por deslizamiento. Esqueleto torácico sin lesiones traumáticas ni infiltrativas evidentes. En cortes superiores de abdomen se identifican burbujas de pneumoperitoneo perihepáticas. Catéter venoso central con extremo a nivel de vena cava superior. Banda densa subdiafragmática.

Impresión:
Se observan imágenes hipocaptantes en relación a ramas basales de arterias pulmonares de ambos lados. Estos hallazgos podrían corresponder a imágenes prestadas por movimiento, impresionando menos posible que corespondan a trombos. De estimarse necesario se sugiere repetir. Extensas opacidades en vidrio esmerilado que hacen plantear como diagnóstico diferencial un compromiso inflamatorio-infeccioso del espacio alveolar por agente oportunista (P. jirovecii, citomegalovirus). Menos probablemente pudiese corresponder a hemorragia alveolar. Correlacionar con antecedentes clínicos y controlar. Pneumoperitoneo.